Hallazgos: Árbol tráqueo-bronquial principal permeable. Opacidades en vidrio esmerilado bilaterales, difusas, de predominio perihiliar y peribroncovascular con aparente respeto de la periferia pulmonar, comprometiendo principalmente el tercio medio y superior de ambos campos pulmonares. No se observa engrosamiento intersticial, nódulos mayores a 4 mm ni focos de condensación. Tampoco derrame pleural ni neumotórax. No se observa linfonodos mediastínicos aumentados de tamaño. Grandes vasos mediastínicos de trayecto y calibre normal. Corazón de tamaño normal.
Impresión: Los hallazgos descritos en el parénquima pulmonar pueden estar en contexto de una neumonía viral o por germen atípico, considerar PCP. Parece menos probable una hemorragia alveolar.